Tomografía computada de tórax

Descripción de hallazgos:
Adecuado contraste de la arteria pulmonar y sus ramas principales. No se observa defectos de llene compatibles con trombos. Tronco arterial pulmonar de calibre normal. Cámaras cardíacas de tamaño normal. No se observa derrame pericárdico. Aorta torácica de calibre conservado, con placas de ateroma parcialmente calcificadas aórticas y en troncos supraaórticos. No se observa adenopatías mediastínicas. No se identifica derrame pleural. Vía aérea principal permeable. Pequeño traqueocele posterolateral derecho. No se observa focos de condensación. Mínimo enfisema centrolobulillar. Cambios postquirúrgicos en el lóbulo superior derecho. Nódulo de 5 mm en el segmento posterior del lóbulo superior derecho (imagen 128), no visible en examen previo. Foco esclerótico en el sexto arco costal derecho compatible con foco de enostosis. Imagen osteolítica de bordes escleróticos en el cuerpo vertebral de T12, de aspecto no agresivo. Quistes renales izquierdos.

Impresión:
Sin evidencia de tromboembolismo pulmonar. Pequeño nódulo de lóbulo superior derecho de naturaleza indeterminada, no evidente en examen previo.